Tomografía computada de tórax

Hallazgos:
Tráquea y bronquios principales permeables. Áreas de bronquioestenosis en el origen de bronquios segmentarios en lóbulo inferior derecho, de aspecto cicatricial. En el segmento anterior del lóbulo superior izquierdo se encuentra un foco de consolidación con broncograma aéreo y un halo en “vidrio esmerilado”. Banda cicatricial en el lóbulo inferior derecho. No observo derrame pleural ni pericárdico. Corazón de tamaño normal, crecimiento en la aurícula izquierda. Aorta torácica de calibre conservado. Algunos linfonodos de tamaño límite alto en ubicación preaórtica. Los cortes del abdomen superior muestran ascitis perihepática y periesplénica.

Impresión diagnóstica:
Foco de consolidación lóbulo superior izquierdo, la presencia de halo en “vidrio esmerilado” plantea una lesión hemorrágica ¿Aspergilosis angioinvasiva? Banda cicatricial atelectásica en el lóbulo inferior derecho. Cardiomegalia.